Informe de TC de tórax
Descripción de hallazgos: Árbol tráqueo-bronquial principal permeable. Grandes vasos mediastínicos de trayecto y calibre normal. Pulmones sin imágenes de condensación ni nódulos tampoco son signos de contusión de laceración pulmonar. No se observa derrame pleural. No se observa linfonodos mediastínicos aumentados de tamaño. Corazón de tamaño normal. En ventana ósea no se observan lesiones traumáticas.
Impresión diagnóstica: Examen sin hallazgos patológicos.